TC DE TÓRAX
HALLAZGOS: Árbol tráqueo-bronquial principal permeable. Pulmones hipoinsuflados. No se observan imágenes categóricas de condensación ni neumotórax.. Moderado derrame pleural bilateral de baja densidad, con signos de loculación a izquierda. Corazón aumentado de tamaño, a expensas de cavidades derechas. No se observa derrame pericárdico. Ateromatosis mixta la predominantemente hipodensa del arco aórtico y en el origen de los vasos supraaórticos. El resto de los grandes vasos mediastínicos presentan trayecto y calibre normal. Adenopatías paratraqueales superior derecha de 10 mm e inferior derecha de 11 mm. No se observa linfonodos mediastínicos aumentados de tamaño. No se identifican rasgos de fractura en el esqueleto torácico. Cambios degenerativos de ambas articulaciones glenohumerales. Gran aumento de volumen y densidad de las partes blandas torácicas izquierdas parcialmente caracterizables.
IMPRESIÓN: Moderado derrame pleural bilateral, con signos de loculación izquierda. Ateromatosis mixta aórtica y de origen de los vasos supraaórticos. Adenopatías paratraqueales superiores e inferiores derechas.